TC DE TÓRAX

HALLAZGOS:
Se logra adecuado contraste a nivel de arteria pulmonar y ramas segmentarias. No se observan defectos de llene sugerentes de trombos. Arteria pulmonar a nivel de la bifurcación de calibre normal. Prominencia de ambas arterias pulmonares principales, la arteria principal derecha mide hasta 23 mm. Cámaras cardiacas de tamaño normal, sin desviación de septo y con relación VD/VI menor a 1. Árbol tráqueo-bronquial principal permeable. Grandes vasos mediastínicos de trayecto y calibre normal. Placas de ateroma calcificadas en el arco aórtico Pulmones sin imágenes de condensación ni nódulos. No se observa derrame pleural. No se observa linfonodos mediastínicos aumentados de tamaño. Dilatación de vía biliar sin causa evidente. Clips quirúrgicos en lecho vesicular. Lesiones renales izquierdas de aspecto quístico.

IMPRESIÓN:
Examen negativo para tromboembolismo pulmonar. Prominencia de arterias pulmonares principales. Ateromatosis aórtica. Incidentalmente, dilatación de vía biliar sin causa evidente.